TC DE TÓRAX
HALLAZGOS: Árbol tráqueo-bronquial principal permeable. Grandes vasos mediastínicos de trayecto y calibre normal. Calcificaciones parietales aorticas. Pulmones disminuidos de volumen. Ambos presentan densidades reticulares de distribución periférica, asociadas a bronquioloectasias por tracción, lo que sugiere fibrosis. No se observa panalización. En ambos pulmones se observa también áreas de atenuación en vidrio esmerilado en zonas que no estaban comprometidas en tomografía computada previa de diciembre del 2009, apreciándose además septos engrosados. Pequeña imagen quistica de 9 mm de diámetro en la língula. No se observa derrame pleural. No se observa linfonodos mediastínicos aumentados de tamaño. Corazón de tamaño normal. Calcificaciones en arterias coronarias.
IMPRESIÓN DIAGNÓSTICA: Enfermedad pulmonar difusa con elementos de fibrosis. Las zonas de vidrio esmerilado y los septos engrosados sugieren un cuadro agudo sobreagregado, que puede corresponder a infección por germen oportunista o exacerbación de su cuadro pulmonar de base.